TC DE TÓRAX
HALLAZGOS: Árbol tráqueo-bronquial principal permeable. No se observan focos de condensación pulmonar, signos de derrame pleural ni neumotórax. Pequeño nódulo en el segmento anterior del lóbulo superior derecho y otro en el segmento apicoposterior del izquierdo, ambos no mayores de 2 mm. Corazón de tamaño normal. Aorta y vena cava permeables. Se observa algunas placas ateromatosas calcificadas en el arco aórtico y en la arteria coronaria descendente anterior. No se observa derrame pericárdico ni adenopatías mediastínicas. El tronco de la arteria pulmonar mide 2 cm. Pequeño nódulo tiroideo derecho de 5 mm.
IMPRESIÓN: Pequeños nódulos pulmonares de aspecto tomográfico indeterminado. Pequeño nódulo tiroideo derecho. Ateromatosis aórtica y de arterias coronarias.